Informe de TC de tórax

Hallazgos:
Adquisición en espiración. Vía aérea principal permeable, con algunas secreciones en el bronquio fuente izquierdo y bronquios segmentarios de los lóbulos inferiores. Tubo traqueal a 42 mm de la carina. Derrame pleural izquierdo moderado y laminar a derecha. Atelectasia - condensación completa del lóbulo inferior izquierdo y de gran parte el lóbulo inferior derecho, también hay atelectasia de los segmentos posteriores del lóbulo superior izquierdo. Vidrio esmerilado en los segmentos anterior del lóbulo superior izquierdo y perihiliar derecho. No se observa neumotórax. Grandes vasos del mediastino de calibre conservado. Cardiomegalia con relación VD/VI mayor de 1. Aumento de grosor de las paredes del VD hasta 5 mm. Prótesis valvulares aórtica y mitral. Leve derrame pericárdico. Contenido hiperdenso en el mediastino anterior, con algunas burbuja de gas, que ejerce discreto efecto de masa sobre la aurícula derecha y la vena cava superior, mide aproximadamente 12 x 3,8 cm en su mayores dimensiones en el plano axial. No se observa colecciones líquidas delimitadas en el mediastino. Catéter subclavio derecho con extremo distal insinuado vena cava superior. Catéter yugular derecho con extremo distal en aurícula derecha. Tubo de ECMO con extremo distal en aurícula derecha. Dos tubo de drenaje mediastínicos anteriores y tubos de drenaje pleurales bilaterales subxifoideos con extremos distales en las regiones apicales del espacio pleural. Algunos linfonodos mediastínicos de hasta 10 mm. Sonda enteral avanzada a abdomen. Electrodos epicárdicos. Clips mediastínicos. Alambres de esternotomía continuos. No se observa lesiones óseas infiltrativas.

Impresión diagnóstica:
Hematoma mediastínico anterior, según lo descrito. Moderado derrame pleural izquierdo y laminar a derecha. Atelectasia - condensación bibasales. Cardiomegalia, con leve hipertrofia ventricular derecha.